Tomografía computada de tórax
Hallazgos: Contraste subóptimo de arteria pulmonar y ramas principales. En estas condiciones, no se identifica el trombo descrito previamente en tronco y ramas principales de la arteria pulmonar. Persiste dilatación y defectos de llene en ramas segmentarias y subsegmentarias de lóbulo medio y lóbulos inferiores compatibles con trombos. El tronco de la arteria pulmonar es de calibre normal, mide 27 mm. Corazón de tamaño conservado, con una relación VD-VI menor a 1. Aorta torácica permeable y de calibre conservado. Linfonodos mediastínicos y supraclaviculares izquierdos aumentados de tamaño, sin cambios significativos. Vía aérea principal permeable. Condensación heterogénea en el lóbulo inferior derecho y atelectasia basal izquierda. Pequeño foco de condensación subpleural en segmento basal anterior del lóbulo inferior derecho. Nódulo pulmonar derecho sin variaciones. No se observa derrame pleural ni neumotórax.
Impresión diagnóstica: Control de tromboembolía pulmonar. Actualmente no se visualiza el trombo de tronco y ramas principales de la arteria pulmonar, persistiendo TEP segmentario y subsegmentario bilateral. Han desaparecido los signos de sobrecarga ventricular derecha. Focos de condensación del lóbulo inferior derecho compatibles con infartos pulmonares. Adenopatías mediastínicas y supraclaviculares izquierdas sin cambios.